Informe de TC de tórax

Hallazgos:
Árbol traqueo bronquial permeable. No se observan focos de condensación ni nódulos sospechosos. Finas opacidades reticulares en la región basal posterior de lóbulos inferiores, sin caracteres de especificidad. Pleura y pericardio sin alteraciones. Corazón de tamaño normal. Grandes vasos mediastínicos de trayecto y calibre normal. No se observa linfonodos mediastínicos aumentados de tamaño. Cambios degenerativos de columna dorsal. No se observan lesiones traumáticas ni infiltrativas del esqueleto óseo torácico.

Impresión:
Sin evidencia de diseminación torácica. Leve alteración pulmonar intersticial sin caracteres de especificidad.